Informe de TC de tórax

Hallazgos:
Examen limitado por artefacto de movimiento respiratorio. Árbol traqueo-bronquial principal permeable, con calcificaciones y engrosamiento bronquial difuso. Como variante anatómica se identifica un lóbulo accesorio para la vena acigos. Derrame pleural bilateral leve a derecha y leve-moderado a izquierda, asociado a atelectasias pasivas bibasales con signos de locuación a izquierda. Tenues opacidades en vidrio esmerilado de los segmentos basales posteriores suprayacente a segmentos basales atelectásicos. Imágenes cistoideas de hasta 12 mm en lóbulo superior e inferior derechos, con el aspecto de enfisema. No se observan nódulos mayores de 3 mm. Pericardio sin alteraciones. Corazón aumentado de tamaño. Aorta de calibre conservado, mide hasta 39 mm en su porción ascendente, con placas de ateroma calcificadas parietales en sus segmentos torácicos, en vasos supra-aórticos y arterias coronarias. Arteria pulmonar aumentada de calibre, mide hasta 30 mm. No se observan linfonodos mediastínicos mayores de 10 mm.. Esqueleto torácico sin lesiones traumáticas ni infiltrativas evidentes, con cambios degenerativos de la columna dorsal baja. En porciones visibles del abdomen se observan ambos riñones dismunuídos de tamaño, con adelgazamiento parenquimatoso difuso. En riñón izquierdo se observa una lesión hipodensa redondeada de 15 mm, no caracterizable en este estudio no contrastado.

Impresión diagnóstica:
Derrrame pleural bilateral asociado a atelectasias bibasales con signos de loculación a izquierda. Dilatación de la arteria pulmonar. Enfisema pulmonar. Ateromatosis de aórta y vasos supra-aórticos.